Tomografía computada de tórax

Hallazgos:
Árbol tráqueo-bronquial principal permeable. Pequeño traqueocele posterior derecho. Grandes vasos mediastínicos de trayecto y calibre normal. Pulmones bien insuflados. Múltiples focos nodulares de relleno alveolar, de distribución preferente peribronquial, el mayor mide 27 mm. y se ubica en segmento medial del LID. Al comparar con radiografia de torax de marzo y abril de este año estos no estaban presentes. Bronquiectasias de ambos lóbulos superiores, asociados a retracción del parénquima compatible con cambios fibróticos secuelares, mayor a izquierda. No se observa derrame pleural. Adenopatía subcarinal de 27 mm Corazón de tamaño normal. Linea venosa central cuyo extremo distal se ubica en aurícula derecha.

Impresión:
Patrón de relleno alveolar nodular multifocal, de reciente aparición, plantea el diagnóstico diferencial entre un proceso infeccioso multifocal, o menos probable enfermedad neoplásica. Se sugiere control.